Tomografía computada de tórax
Descripción de hallazgos: Árbol traqueo-bronquial principal permeable. Las bronquiectasias varicosas de los bronquios segmentarios y subsegmentarios de los lóbulos superiores han aumentado levemente de calibre, con mayor engrosamiento de las paredes bronquiales, asociado a la presencia de numerosos nódulos centrolobulillares con distribución en “árbol en brote” pequeños focos de relleno alveolar de predominio periférico que se acompañan de leve retracción del parénquima adyacente. Leve progresión de las bronquiectasias y de la atelectasia de la língula. Las bronquiectasias de los segmentos superiores de los lóbulos inferiores se mantienen sin cambios. Nódulo calcificado de 6 mm, en el segmento lateral del lóbulo medio, benigno. Tenue patrón de atenuación en mosaico pulmonar bilateral. Superficies pleurales y pericardio sin alteraciones. No se observa derrame pleural. Corazón de tamaño normal. Grandes vasos mediastínicos de trayecto y calibre normales. Adenopatía subaórticas de 11 mm, estable. No se observa otros linfonodos mediastínicos aumentados de tamaño. Esqueleto torácico sin lesiones.
Impresión: Pequeños focos de relleno alveolar y signos de bronquiolitis infecciosa en lóbulos superiores. Entre los diagnósticos diferenciales considerar aspergilosis broncopulmonar alérgica e infección por micobacterias. Bronquiectasias bilaterales, con progresión en los lóbulos superiores y algunos signos de bronquiolitis constrictiva. Adenopatía subaórtica, estable.